TC DE TÓRAX

HALLAZGOS:
Examen técnicamente adecuado, con buena opacificación de la arteria pulmonar y sus ramas. Aorta torácica de calibre y trayecto conservados en todos sus segmentos. Segmento Medida (mm) Anillo valvular aórtico 27 x 20 Porción sinusal 36 x 36 x 37 Unión sino-tubular 25 Aorta ascendente proximal 28 Aorta ascendente distal 26 Arco aórtico transverso 23 Arco aórtico distal 24 Istmo 22 Aorta descendente 23 Aorta infradiafragmática 21 No se observan defectos de llene en el árbol arterial pulmonar compatibles con trombos. Tronco de la arteria pulmonar de 26 mm de diámetro. Cámaras cardiacas de tamaño conservado, con relación VD/VI < 1. Ateromatosis cálcica coronaria. Grandes vasos mediastínicos de calibre y trayecto normal. Placa parietal calcificada en el tronco arterial braquiocefálico. No se observan linfonodos mediastínicos aumentados de tamaño. Superficies pleurales y pericardio sin alteraciones. Árbol traqueo-bronquial principal permeable. Pulmones adecuadamente insuflados, sin imágenes de condensación ni nódulos sospechosos mayores a 5 mm. Granulomas calcificados en ambos lóbulos superiores y en el segmento superior del LII. Opacidades reticulares de aspecto cicatricial en el segmento apicoposterior del LSI y en menor medida en el segmento posterior del LSD. Esqueleto torácico sin lesiones traumáticas ni infiltrativas evidentes. Glándula tiroides aumentada de tamaño.

IMPRESIÓN DIAGNÓSTICA:
Opacidades reticulares de aspecto cicatricial en ambos lóbulos superiores, mayor a izquierda. Ateromatosis cálcica de las arterias coronarias. Ateromatosis calcificada del tronco arterial braquiocefálico. Bocio.